TOMOGRAFÍA COMPUTADA DE TÓRAX
ANTECEDENTES: Neoplasia de recto operado. Se compara con tomografía de 12 de julio de 2019.
HALLAZGOS: Vía aérea permeable. Parénquima sin focos de condensación ni nódulos sospechosos. Pleura normal. Vía venosa en vena cava superior. Aorta de trayecto y calibre conservado. Arteria pulmonar de calibre normal. Corazón sin variaciones. Linfonodos hiliares y mediastínicos de tamaño normal. Esófago de grosor conservado. Linfonodos axilares levemente aumentados de tamaño de hasta 15 mm. Estructura ósea sin lesiones.
IMPRESIÓN DIAGNÓSTICA: Examen sin evidencia de diseminación intratorácica. Adenopatías axilares bilaterales inespecíficas.